DESCRIPCIÓN DE HALLAZGOS: Árbol traqueo-bronquial principal permeable. Se mantienen los dos nódulos en vidrio esmerilado en el lóbulo superior derecho (imagen 90 y 103, serie 4) y el nódulo sólido basal posterior derecho (imagen 173, serie 4), sin cambios. Han aparecido pequeños focos de vidrio esmerilado peribroncovasculares en todos los lóbulos, levemente mayores en lóbulos superiores y a derecha. Moderado enfisema centrolobulillar. No se observa derrame pleural ni neumotórax. Corazón de tamaño normal. Calcificaciones coronarias y del plano valvular aórtico. Se mantiene sin variación el nódulo parcialmente calcificado de la aurícula izquierda. No se observa derrame pericárdico. Grandes vasos mediastínicos de calibre normal. Ateromatosis cálcica del arco aórtico, vasos supraaórticos y aorta descendente. Reservorio de quimioterapia en el tejido celular subcutáneo prepectoral derecho con extremo distal del catéter en VCS. No se observan linfonodos aumentados de tamaño. Nódulos tiroideos hipodensos bilaterales, sin variación. No se observa lesiones óseas de aspecto agresivo. Secuela de fractura del 10º arco costal anterior derecho.
IMPRESIÓN: Aparición de focos de vidrio esmerilado bilaterales, de aspecto inflamatorio. Estabilidad de los nódulos pulmonares derechos. Resto del estudio sin variación significativa que consignar.